TC de tórax

Hallazgos:
Tubo traqueal en posición alta, a 78 mm de la carina. Reducción casi completa de la condensación del LID y LM, persistiendo algunas áreas de vidrio esmerilado y relleno alveolar basales posteriores derechas. Reducción del tamaño de la atelectasia del LII, con algunas áreas de menor atenuación que pueden corresponder a secreciones bronquiales. Derrame pleural izquierdo de menor cuantía que en examen anterior, sin signos de tabicación. Se ha retirado tubo de drenaje pleural derecho. Leve derrame derecho. Pericardio sin alteraciones. Corazón de tamaño normal. Grandes vasos mediastínicos de calibre y trayecto conservado. Catéteres venosos derechos y subclavio izquierdo con extremos distales en vena cava superior. No se observan linfonodos aumentados de tamaño en el mediastino. Sonda enteral con extremo distal en estómago. Ascitis de similar cuantía que examen anterior. Edema de las partes blandas de la región tóraco-cervical izquierda, sin colecciones y sin cambios. Esqueleto torácico sin lesiones destructivas evidentes.

Impresión diagnóstica:
Regresión casi completa de los focos de relleno alveolar bilateral y la atelectasia basal izquierda. Derrame pleural bilateral, leve. Leve ascitis. Tubo traqueal en posición alta.